TC de tórax

Descripción de hallazgos:
Árbol traqueobronquial principal permeable. No se observa focos de condensación ni nódulos sospechosos. Persisten las opacidades parenquimatosas en banda asociadas a leve dilatación bronquiolar de aspecto residual post tratamiento de la región medial del pulmón izquierdo, sin cambios. No se observa derrame pleural ni pericárdico. Ha aparecido una imagen nodular con densidad líquida de aproximadamente 18 mm en la superficie diafragmática derecha. No se observa linfonodos mediastínicos ni hiliares mayores a 10 milímetros. Grandes vasos mediastínicos de trayecto calibre normal. Corazón de tamaño normal. Esqueleto torácico sin alteraciones. Suturas metálicas paravertebrales izquierdas.

Impresión diagnóstica:
Aparición de pequeño nódulo con densidad líquida basal derecho, de naturaleza indeterminada.